Informe de TC de tórax

Hallazgos:
Árbol traqueobronquial principal permeable. Pulmones con al menos 30 imágenes nodulares y masas bilaterales, con densidad de partes blandas, no calcificadas, de densidad heterogénea, algunas hipodensas de aspecto necrótico, la mayor de 43 mm (imagen 146) ubicada en segmento basal lateral de lóbulo inferior izquierdo, algunas determinan compresión broncovascular. Retículo de distribución subpleural de predominio superior, bilateral, asociado a algunas bronquiolectasias por tracción. No se observa panal. Superficies pleurales y pericardio sin alteraciones. Corazón de tamaño normal. Calcificaciones coronarias. Grandes vasos mediastínicos de trayecto y calibre normales. Adenopatías subcarinales de hasta 12 mm. No se observa otros linfonodos mediastínicos mayores a 10 mm. Esqueleto torácico sin lesiones traumáticas ni infiltrativas.

Impresión:
Nódulos y masas pulmonares bilaterales compatibles con implantes secundarios. Adenopatías subcarinales. Ateromatosis coronaria.